TOMOGRAFÍA COMPUTADA DE TÓRAX
DESCRIPCIÓN DE HALLAZGOS: Examen con buena opacificación, con artefacto de movimiento respiratorio en las bases. No se observa defectos de llene en el árbol arterial pulmonar compatibles con trombos. Aumento de tamaño de cavidades derechas asociado a dilatación del tronco de la arteria pulmonar hasta 32 mm de diámetro. Restantes vasos mediastínicos sin alteraciones. Ateromatosis calcificada aorto-coronaria y supraaórtica. Adenopatía paraaórtica de 12 mm. No se observa derrame pleural. Mínimo derrame pericárdico. Tráquea y bronquios principales permeables. Extenso compromiso pulmonar difuso caracterizado por disminución del volumen pulmonar, con extensas bronquiectasias por tracción a través de de vidrio esmerilado difuso homogéneo, principalmente en los lóbulos inferiores, con algunas áreas de panalización, también en los lóbulos inferiores. Estos hallazgos se encuentran en menor medida en el lóbulo medio y regiones anteriores de los lóbulos superiores.Dicho compromiso se asocia a aéreas parcheadas de vidrio esmerilado en las áreas de parénquima sano de los lóbulos superiores. No se observa focos de condensación ni nódulos sospechosos. Cambios degenerativos de la columna dorsal. Tiroides aumentada de tamaño.
IMPRESIÓN DIAGNÓSTICA: Examen sin evidencias de tromboembolismo pulmonar. Enfermedad intersticial difusa fibrótica avanzada, pudiera corresponder a una NSIP fibrosa, con focos de vidrio esmerilado sobreagregados, que pueden estar en contexto de exacerbación o infección sobreagregada. Signos de hipertensión pulmonar. Ateromatosis calcificada aortocoronaria y supraaórtica. Adenopatía mediastínica paraaórtica. Bocio difuso.